Hallazgos: Nódulo de 4 mm apical derecho, sin cambios, desde el año 2013. Pequeño nódulo paracisural derecho de 3 mm, también sin variaciones. No se observan focos de condensación. No se observa derrame pleural. Corazón y grandes vasos mediastinicos sin cambios. No se observan adenopatías hiliares o mediastínicas. Pectus excavatum.
Impresión: Examen sin cambios al comparar con estudios previos.